TC de tórax

Descripción de hallazgos:
Árbol traqueo bronquial principal permeable. Nódulo calcificado del segmento lingular inferior de 5 mm, de aspecto benigno. No se observan imágenes de condensación ni áreas de vidrio esmerilado. No se observa derrame pleural ni neumotórax. Superficies pleurales lisas. Finas bandas atelectásicas bibasales. Corazón de tamaño normal. Pericardio fino, sin derrame. Grandes vasos mediastínicos de calibre y trayecto normal. La aorta ascendente mide 32 mm y el tronco de la arteria pulmonar mide 28 mm. No se observan linfonodos mediastínicos aumentados de tamaño. Esqueleto óseo torácico sin lesiones. Catéter venoso yugular derecho con su extremo distal a nivel del tronco braquicefálico derecho.

Impresión diagnóstica:
Examen sin hallazgos significativos.